TC de tórax

Descripción de hallazgos:
Tráquea y bronquios permeables, de calibre conservado. Tenue enfisema pulmonar centro lobulillar. Aumento de atenuación en vidrio esmerilado en las regiones medias y superiores de ambos pulmones de predominio centro-lobulillar. Bandas cicatriciales con leve disminución de volumen en el segmento posterior del lóbulo superior y granulomas calcificados. No se observan focos de condensación. No se observan nódulos pulmonares sospechosos. No se observa derrame pleural. Grandes vasos del mediastino de trayecto y calibre conservado. Placas de ateroma en la pared aórtica y en arterias coronarias. Stent coronarios. Corazón de tamaño normal. Pericardio sin alteraciones. Linfonodos mediastínicos de tamaño normal. Linfonodos hiliares prominentes. Pequeño foco de enostosis en T2. Disminución de altura del cuerpo vertebral de L1.

Impresión:
Enfisema pulmonar. Signos tomográficos de bronquiolitis respiratoria. Cambios cicatriciales en el segmento posterior del lóbulo superior derecho. Arterio-esclerosis aórtica y coronaria. Aplastamiento parcial del cuerpo vertebral de L1.